Tomografía computada de tórax

Hallazgos:
Traquea y bronquios principales de calibre normal, permeables. Nódulo sólido subpleural, de 5 mm, bien definido, en el segmento basal lateral del LII. Densidad lineal apical derecha de aspecto cicatricial. No se observa foco de condensación. Grandes vasos mediastínicos de calibre conservado. La arteria pulmonar mide 29 mm, la aorta ascendente 30 mm y la descendente 22 mm. No se observan linfonodos mediastínicos, hiliares ni parietales aumentados de tamaño. Pleura y pericardio sin alteraciones. Corazón de tamaño normal. Estructura ósea sin alteraciones significativas.

Impresión:
Nodulo pulmonar izquierdo de naturaleza indeterminada. /addendum 7/30/2013 Addendum done by: GPR Addendum: Se revisa el examen dado los antecedentes, el cual demuestra la presencia de lesiones óseas líticas compatibles con implantes secundarios.